Hallazgos: Árbol tráqueo-bronquial principal permeable. Pulmones bien insuflados, sin imágenes de condensación ni nódulos. Opacidades retractiles periféricas en ambos vértices pulmonares, mayor a derecha. No hay lesiones pulmonares cavitadas. Escaso enfisema aislado. No se observa derrame pleural. Grandes vasos mediastínicos de trayecto y calibre normal. No se observa linfonodos mediastínicos aumentados de tamaño. Corazón de tamaño normal. Calcificación arciforme cercana al bacinete vesicular, puede corresponder a diminuto aneurisma.
Impresión: Sin lesiones pulmonares atribuibles a vasculitis. Cicatrices parenquimatosas de los vértices pulmonares.